Tomografía computada de tórax
Hallazgos: Tráquea y bronquios permeables, de calibre normal. Parénquima pulmonar de estructura conservada, sin focos de condensación ni nódulos sospechosos. No se observa derrame pleural. Corazón y grandes vasos sin variaciones. No se observan adenopatías mediastínicas.
Impresión: Examen sin hallazgos significativos.